Informe de TC de tórax

Hallazgos:
Artefacto movimiento que limita parcialmente estudio. Árbol traqueo bronquial principal permeable, con tubo traqueal a 35 mm de la carina. Se ha agregado leve derrame pleural derecho y laminar izquierdo, sin signos de loculación. Han aparecido tenues opacidades parcheadas en vidrio esmerilado, de predominio peribroncovascular, en lóbulos superiores y el lóbulo inferior derecho, que puede estar en contexto de congestión o bien corresponder a focos inflamatorios - infecciosos incipientes. Signos de enfermedad pulmonar instersticial con elementos de fibrosis caracterizado por engrosamiento septal periférico bilateral, opacidades reticulares y escasas bronquiolectasias por tracción, sin cambios. Bandas de la retráctil con componente nodular de 8 mm apical del lóbulo superior derecho, sin cambios. Atelectasia pasiva parcial del lóbulo inferior derecho y subsegmentarias en lóbulo inferior izquierdo. Corazón aumentado de tamaño con dilatación biauricular y del VD. No se observa derrame pericárdico. Grandes vasos mediastínicos de calibre normal. Ateromatosis aortica y de vasos supraaorticos. Catéter venoso central yugular derecho con extremo distal en vena cava superior. Adenopatía paratraqueal inferior derecha de 10 mm, inespecífica. Resto sin cambios significativos que consignar.